TOMOGRAFÍA COMPUTADA DE TÓRAX
HALLAZGOS: Arbol traqueobronquial principal permeable. Aumento de grosor de las paredes de aorta ascendente y arco aórtico, con densificación del tejido adiposo mediastínico adyacente, rodeando en manguito vasos supraaórticos así como ambas ramas de la arteria pulmonar, éstas últimas con discreta disminución de calibre a ese nivel. Nódulo sólido de 6 mm en el segmento basal lateral del lóbulo inferior izquierdo. Nódulo sólido de 3 mm de diámetro en el segmento basal posterior del lóbulo inferior izquierdo. Nódulo sólido de 3 mm de diámetro en el segmento basal lateral del lóbulo inferior. Calcificaciones en el territorio de arterias coronarias. Camaras cardiacas de tamaño normal. No se observa derrame pleural. Aumento de tamaño del lóbulo tiroideo derecho por nódulo hipodenso de 3 cm de diámetro.
IMPRESIÓN DIAGNÓSTICA: Imágenes compatibles con aortitis y periaortitis. Pequeños nódulos pulmonares de naturaleza indeterminada.